Descripción de hallazgos: Examen técnicamente adecuado Aorta torácica con extensa ateromatosis y dilatación aneurismática de la aorta ascendente de hasta 41 mm, con disección que se inicia inmediatamente distal a la emergencia de la subclavia izquierda y se extiende hasta el hiato diafragmático, con trombosis del lumen falso en el tercio distal. En el arco aórtico y en el tercio distal defectos de llene intraluminales adosados a la pared, compatibles con trombo intraluminal. El resto de los grandes vasos mediastínicos sin alteraciones. No se observan linfonodos mediastínicos aumentados de tamaño. Superficies pleurales y pericardio sin alteraciones. Árbol traqueo-bronquial principal permeable. Pulmones adecuadamente insuflados, sin imágenes de condensación ni nódulos. Enfisema paraseptal sustancial, con algunos moldes de hasta 29 mm en lóbulos superiores y moderada cantidad de enfisema centrolobulillar. Esqueleto torácico sin lesiones. Nódulo tiroideo derecho de 15 mm.
Impresión: Disección aórtica Stanford B, sin signos de complicación. Ateromatosis aórtica, con trombos intraluminales en arco aórtico y aorta descendente distal. Enfisema pulmonar. Nódulo tiroideo derecho.